TC de tórax
Hallazgos: Árbol traqueo-bronquial principal permeable. No se observa imágenes de condensación. Pequeños nódulos de hasta 3 mm en los lóbulos superiores y en el lóbulo inferior derecho, estables respecto de estudio previo. No ha aparecido otros nódulos. Superficies pleurales y pericardio sin alteraciones. Corazón de tamaño normal. Grandes vasos mediastínicos de trayecto calibre normales. No se observa linfonodos mediastínicos aumentados de tamaño. Esqueleto torácico sin lesiones destructivas evidentes. Cambios degenerativos dorsales multisegmentarios, con acuñamiento anterior de cuerpos vertebrales dorsales medios e inferiores.
Impresión: Pequeños nódulos pulmonares de naturaleza indeterminada, estables.